Descripción de hallazgos:
El compromiso pulmonar difuso no presenta cambios al comparar con estudio previo. Se compara los nódulos ubicados en los siguientes segmentos: Posterior del lóbulo inferior derecho: 6.2 mm. (6.1 mm.). Superior del lóbulo inferior izquierdo 5.9 mm. (6 mm.). Lateral del lóbulo inferior izquierdo 5.3 mm. (5 mm.). Restos de los nódulos visualizados en estudio anterior están presentes e impresionan también sin variaciones. No se observan focos de consolidación pulmonar. Superficies pleurales normales. Grandes vasos de configuración y calibre conservado. Corazón de tamaño normal.

Impresión:
Compromiso pulmonar difuso sin variaciones. Nódulos pulmonares estables al comparar con estudio de septiembre del 2011.